TC de tórax
Hallazgos: Vía aérea principal permeable. No se observa focos de condensación ni nódulos sospechosos. Leve engrosamiento liso del intersticio axial y periférico bilateral. No se observa derrame pleural. Grandes vasos mediastínicos de calibre normal. Extensas calcificaciones aórticas y coronarias. El score de calcio coronario estimado en 1333.8 UA. Corazón de tamaño normal. Mínima cantidad de líquido pericárdico. Pequeña adenopatía paratraqueal inferior derecha de 11 mm, inespecífica. Pequeña hernia hiatal por deslizamiento. Sin lesiones óseas de carácter agresivo, cambios degenerativos en columna vertebral, con mayor compromiso cervical bajo. Hernia de en la pared abdominal de la línea media supraumbilical, con contenido adiposo. Pequeños divertículos en las porciones visibles del colon descendente, sin signos de complicación. Calcificaciones en el seno renal derecho.
Impresión diagnóstica: Significativa disminución de los signos de edema pulmonar. Extensa ateromatosis aortocoronaria. Pequeña hernia hiatal.